Tomografía computada de tórax
Descripción de hallazgos: Arbol tráqueo bronquial principal permeable. Enfermedad pulmonar difusa caracterizada por vidrio esmerilado y retículo intralobulillar asociado en algunas a bronquiolectasias por tracción lo que indica fibrosis. No se observa panal. La distribución del compromiso es de lóbulos superiores e inferiores, sin un claro predominio en el eje axial (periférico y central peri-bronco vascular). Se identifica algunos quistes pulmonares bilaterales, el mayor de aproximadamente 3 cm. en el segmento lingular inferior. También se observa varios nódulos pulmonares sólidos entre 4 y 7 mm. de diámetro. Linfonodos discretamente aumentados de tamaño en mediastino medio, subcarinales y paratraqueales. Cámaras cardíacas de tamaño dentro de rangos normales. No se observa lesiones óseas.
Impresión: Enfermedad pulmonar difusa con elementos de fibrosis sin un patrón típico de UIP. Por el vidrio esmerilado, el compromiso de los lóbulos superiores y la presencia de quistes pulmonares cabe plantear la posibilidad de una neumonitis por hipersensibilidad. Nódulos pulmonares sólidos bilaterales de naturaleza indeterminada.